HALLAZGOS: Artefacto por movimiento respiratorio y adquisición en espiración, que degrada la calidad de imagen. Adecuado contraste de la arteria pulmonar y sus ramas principales. No se observa defecto de llene sugerentes de trombos. Tronco arterial pulmonar de calibre normal. Corazón aumentado de tamaño a expensas de las aurículas, especialmente de la aurícula izquierda. Relación VD/VI menor de 1. No se observa derrame pericárdico. Extensas calcificaciones en arterias coronarias. Aorta torácica elongada, de calibre conservado, con placas de ateroma parcialmente calcificadas parietales, así como los troncos supraaórticos. No se observa linfonodos mediastínicos mayores de 10 mm. Linfonodo hiliar izquierdo de 10 mm, inespecífico. No se observa derrame pleural. Ascenso del hemidiafragma derecho. Vía aérea central permeable, con algunas secreciones en la tráquea. Atelectasias parciales bibasales. No se observa focos de condensación. Pequeño nódulo subpleural de 4 mm en el segmento lateral del lóbulo medio. Dudosas opacidades reticulares finas periféricas pulmonares, no caracterizables por artefacto de movimiento. Fractura no desplazada del noveno arco costal derecho, con signos de consolidación en evolución. Acuñamiento de cuerpo vertebral T11.
IMPRESIÓN: Sin evidencias de tromboembolismo pulmonar. Ateromatosis aortocoronaria. Fractura costal derecha. Acuñamiento vertebral de T11.